Hallazgos:
Se observan múltiples masas con densidad de partes blandas en la base pulmonar izquierda formando un conglomerado y una masa de 7 cm en el lóbulo medio con aspecto de implantes secundarios, asociado a extenso derrame pleural izquierdo que determina atelectasia completa del pulmón ipsilateral y desviación del mesdiastino a la derecha. Signos de leve compresión extrínseca de venas pulmonares izquierdas y de la aurícula correspondiente. Grandes vasos mediastínicos de trayecto conservado. Árbol tráqueo-bronquial principal permeable. No se observa linfonodos mediastínicos aumentados de tamaño. Corazón de tamaño normal.No hay derrame pericárdico. Múltiples lesiones hipovasculares hepáticas con aspecto de implantes secundarios.

Impresión:
Múltiples masas pulmonares con aspecto de implantes secundarios.Severa cantidad de derrame pleural izquierdo asociado a atelectasia completa del pulmón ipsilateral y desviación mediastínica a la derecha. Múltiples lesiones focales hepáticas con aspecto de implantes secundarios. Correlacionar con antecedentes clínicos.